TC DE TÓRAX
HALLAZGOS: Vía aérea principal permeable. No se observan imágenes de condensación. Persisten algunos nódulos pulmonares menores de 4 mm sin variaciones. Ha aparecido un nódulo en vidrio esmerilado de 6 mm en el segmento superior del lóbulo inferior izquierdo. No se observa derrame pleural. Grandes vasos mediastínicos de calibre conservado. Linfonodos mediastínicos de tamaño habitual.
IMPRESIÓN DIAGNÓSTICA: Pequeños nódulos pulmonares bilaterales estables en tamaño. Nódulo en vidrio esmerilado del lóbulo inferior izquierdo de reciente aparición. Se sugiere controlar en 3 meses.